TC DE TÓRAX
DESCRIPCIÓN DE HALLAZGOS: Moderado derrame pleural izquierdo loculado con un lóculo que se introduce en la cisura mayor. Condensación de segmentos basales del lóbulo inferior izquierdo con broncograma aereo, sin evidencias de necrosis. Condensación en segmento lingular. En el pulmón derecho se observa una banda lineal atelectásica en el lóbulo inferior y mínima condensación subpleural basal posterior. Grandes vasos de calibre y configuración normal. Corazón de tamaño conservado. Linfonodos mediastínicos levemente aumentados de tamaño, posiblemente reactivos. La vasculatura pulmonar es parcialmente evaluable, pero no se observan imágenes sugerentes de trombos en su interior.
IMPRESIÓN DIAGNÓSTICA: Condensación pulmonar en lóbulo inferior izquierdo y língula, asociado a moderado derrame pleural izquierdo loculado.